TOMOGRAFÍA COMPUTADA DE TÓRAX

HALLAZGOS:
Árbol tráqueo-bronquial principal permeable. Ha aparecido un foco de condensación en el LSI, que compromete el segmento anterior e impide la evaluación del nódulo sólido descrito en examen previo. No han aparecido otros nódulos. La enfermedad pulmonar intersticial difusa fibrótica se encuenta estable y no ha aparecido panal. No se observa derrame pleural. Corazón de tamaño normal. Pericardio sin alteraciones. Dilatación del tronco de la arteria pulmonar, mide 32 mm, sin variaciones. Resto de los grandes vasos mediastínicos de calibre y trayecto normales. Ateromatosis aórtica. No se observa linfonodos mediastínicos ni hiliares aumentados de tamaño. Esqueleto torácico sin lesiones infiltrativas evidentes. Reservorio de quimioterapia pectoral derecho con catéter con extremo distal insinuado en aurícula derecha.

IMPRESIÓN DIAGNÓSTICA:
Foco de condensación del LSI, que impide la evaluación del nódulo pulmonar descrito en estudio previo. Enfermedad pulmonar intersticial difusa fibrótica, sin elementos de progresión. Resto sin variaciones. Se sugiere controlar en 3 - 4 semanas